TC de tórax

Descripción de hallazgos:
Árbol traqueobronquial principal permeable. Focos parchados en vidrio esmerilado en el lóbulo superior izquierdo y en segmentos basales del lóbulo inferior izquierdo. Atelectasia completa del lóbulo inferior derecho y parcial del lóbulo medio y atelectasias subsegmentarias en lóbulo superior derecho y segmentos basales del LII. En la regiones pulmonares evaluables no se observa aparición de nódulos sólidos. Derrame pleural derecho masivo, con densidad líquida y signos de loculación, determina desplazamiento de estructuras mediastínicas a izquierda. Presenta algunas burbujas de gas en su interior. Derrame pleural laminar a izquierda. Grandes vasos mediastínicos de trayecto y calibre habitual. Corazón de tamaño normal, sin derrame pericárdico significativo. No se observa linfonodos mediastínicos aumentados de tamaño. Esqueleto óseo sin lesiones de aspecto agresivo. Reservorio de quimioterapia en hemitórax derecho con catéter venoso yugular derecho con su extremo distal en la vena cava superior. Catéter venoso yugular izquierdo, con extremo distal en vena cava superior.

Impresión:
Masivo derrame pleural derecho loculado. Focos de vidrio esmerilado pulmonares izquierdos, de probable etiología inflamatoria - Infecciosa.